Descripción de hallazgos: Árbol tráqueo bronquial principal permeable. No se identifica imágenes de condensación. Atelectasia lingular segmentaria. Nódulos pulmonares sólidos de 5 mm en el segmento basal lateral del lóbulo inferior derecho (imagen 242), en el segmento basal posterior del lóbulo inferior izquierdo (imagen 294) y en el segmento basal lateral del lóbulo inferior izquierdo (imagen 245). No se identifica derrame pleural ni neumotórax. Corazón de tamaño normal. Leve derrame pericárdico. Adenopatías cervical baja de 14 mm a izquierda. Resto de linfonodos mediastínicos de tamaño conservado. Fracturas costales antiguas en el tercer, cuarto, quinto, sexto y séptimos arcos costales derechos y en el cuarto, quinto, sexto y séptimo arco costal izquierdo, así como en el tercio proximal de la clavícula derecha. No se identifican lesiones óseas infiltrativas. Nódulo tiroideo izquierdo de 20 mm.
Impresión: Pequeños nódulos pulmonares bilaterales de naturaleza indeterminada. Adenopatías cervical baja izquierda, inespecífica. Nódulo tiroideo izquierdo. Leve cantidad de líquido pericárdico.